Hallazgos:
Tráquea y bronquios principales permeables. Leve dilatación de algunas ramas bronquiales en língula. No se observa imagen condensación. Dos nódulos pulmonares paracisurales derechos, de 3mm (imagen 146) y 8 mm (imagen 158), este último de morfología poligonal y adosado, con aspecto de linfonodo intrapulmonar. Nódulo sólido derecho de 4 mm en lóbulo medio (imagen 208). Pericardio sin alteraciones. No se observa derrame pleural. Grandes vasos mediastínicos de calibre y trayecto normales. Corazón de tamaño normal. No se observan linfonodos mediastínicos mayores de 10 mm. Tejido remanente tímico en mediastino anterior. Esqueleto torácico sin lesiones de aspecto infiltrativo evidentes. Cambios degenerativos en columna dorsal. Hernia hiatal por deslizamiento. Lesión renal izquierda cortical de aspecto quístico.

Impresión diagnóstica:
Nódulos pulmonares de naturaleza indeterminada. Hernia hiatal.